Tomografía computada de tórax

Hallazgos:
Árbol traqueo-bronquial principal permeable. Artefacto en movimiento que degrada la calidad de la imagen para la evaluación del parénquima, en este contexto se observa aparente aumento del compromiso por vidrio esmerilado en lóbulo medio y lóbulo inferior derecho. Persisten las opacidades en vidrio esmerilado de predominio en el LSI, así como también las condensaciones nodulares periféricas bilaterales en segmentos posteriores y lóbulos inferiores. No se han agregado nuevas imágenes de condensación. El compromiso propio de la enfermedad pulmonar intersticial pulmonar fibrosante no presenta cambios significativos. Resolución del neumotórax derecho, persistiendo el leve derrame pleural ipsilateral, aunque de menor cuantía. Leve derrame pleural izquierdo, algo mayor con respecto a estudio previo. Se ha retirado el catéter de drenaje pleural tipo pigtail derecho. Corazón aumentado de tamaño. Tronco de la arteria pulmonar aumentado de calibre, mide 33 mm de diámetro. Persisten aumentadas de tamaño las adenopatías mediastínicas, hiliares bilaterales y retrocrurales, algunas de las cuales configuran conglomerados. Las adenopatías cervicales inferiores bilaterales, tampoco muestran variación significativa. Resto del estudio sin cambios significativos.

Impresión:
Enfermedad pulmonar intersticial difusa fibrótica con patrón de UIP. Persistencia del extenso compromiso pulmonar alveolar e intersticial bilateral sobreagregado ya conocido, con leve aumento del compromiso por vidrio esmerilado según lo descrito. No se han agregado nuevos focos de condensación. Resolución del neumotórax derecho, persistiendo leve derrame pleural ipsilateral de menor cuantía. Persiste leve derrame pleural izquierdo. Resto del examen sin cambios significativos.